TC de tórax

Descripción de hallazgos:
Árbol traqueo-bronquial principal permeable. Nódulos sólidos en todos los lóbulos pulmonares, de distribución aleatoria, los mayores cavitados, de hasta 7 mm, en el segmento superior del lóbulo inferior izquierdo (imagen 165 y 157). Bandas atelectásicas en lóbulos inferiores. No se observan focos de condensación. Mínimo enfisema pulmonar centroacinar. Superficies pleurales y pericardio sin alteraciones. Corazón de tamaño normal. Grandes vasos mediastínicos de trayecto y calibre normales. Adenopatías diafragmáticas anteriores y posteriores derechas de hasta 8 mm. No se identifican lesiones óseas de aspecto agresivo.

Impresión:
Nódulos pulmonares bilaterales, sugerentes de compromiso metastásico. Pequeñas adenopatías diafragmáticas.